Informe de TC de tórax

Hallazgos:
Árbol tráqueo-bronquial principal permeable. Leve engrosamiento de la pared de la traquea y ed paredes bronquiales en forma difusa. Secreciones bronquiales en el LII y en la traquea. Atelectasia cicatricial en el segmento apical del LSD con dilatación bronquial. Enfisema pulmonar centrolobulillar y paraseptal con bulas bilaterales de hasta 9 cm de diámetro, mayor en los lóbulos superiores. Nódulo de 3 mm en el segmento posterior del LSD. Grandes vasos mediastínicos de trayecto y calibre normal. Calcificaciones parietales aórticas y de arterias coronarias. Estenosis del origen del la arterias subclavia izquierda. No se observa derrame pleural. Linfonodos mediastínicos e hiliares levemente aumentados de tamaño. Corazón de tamaño normal. Fracturas costales antiguas.

Impresión:
Enfisema centrolobulillar y paraseptal bilateral de predominio en lóbulos superiores asociado a bulas bilaterales. Atelectasia cicatricial en el segmento apical del lóbulo superior derecho. Signos inflamatorios bronquiales. Estenosis de la arteria subclavia izquierda en su origen.